Tomografía computada de tórax
Descripción de hallazgos: En el lumen del bronquio fuente izquierdo se observa un stent metálico endobronquial. Se muestra ocupación importante, aunque parcial, de la región distal del lumen que puede ser por secreciones o hiperplasia mucosa. Distal a esto hay dilatación bronquial e impactación mucosa de la vía aérea en los bronquios mayores visibles. El pulmón adyacente, enfisematoso, no presenta imágenes de condensación ni signo de compromiso intersticial. Se visualizan varios nódulos, de hasta 5 mm. de diámetro, sin cambios al comparar con estudio anterior. En el pulmón derecho se observan atelectasia cicatricial en el segmento apical del lóbulo superior asociado a ocupación periférica del espacio aéreo, sin variaciones significativas. En el lóbulo inferior se observa un nódulo de 4 mm., también sin variaciones. En el mediastino persiste imagen de partes blandas que rodea las estructuras bronquiales especialmente izquierdas de similares características y dos adenopatías paratraqueales superiores y posteriores de 2.2 y 1.1 cm. ambas también sin cambios. Corazón de tamaño normal. Hernia hiatal.
Impresión: Ca pulmonar recidivado. Stent en el bronquio fuente izquierdo con ocupación importante de la región distal del lumen, que puede corresponder a secreciones o hiperplasia mucosa. Impactación mucosa de la vía aérea del lado izquierdo. Nódulos pulmonares bilaterales sin variaciones al comparar con estudio anterior. Compromiso mediastínico ganglionar sin variaciones significativas.